Tomografía computada de tórax

Descripción de hallazgos:
Árbol traqueo-bronquial principal permeable. Trazas de enfisema pulmonar centrolubulillar. Campos pulmonares sin imágenes de condensación ni nódulos. Se mantiene sin cambios el linfonodo subpleural del lóbulo medio. No se observa derrame pleural ni neumotórax. Corazón de tamaño normal. Pericardio sin alteraciones. Grandes vasos mediastínicos de calibre normal. El tronco de la arteria pulmonar mide 22 mm. No se observan adenopatías mediastínicas. No se identifican lesiones óseas de aspecto agresivo. Reservorio de quimioterapia en región pectoral derecha, con extremo distal de catéter en unión cavo-atrial. Se mantienen los pequeños nódulos tiroideos bilaterales.

Impresión:
Examen sin evidencias de diseminación torácica.